Tomografía computada de tórax

Hallazgos:
Tubo de traqueostomía con extremo distal a 40 mm de la carina. Tráquea y bronquios principales permeables. Engrosamiento bronquial bilateral, con contenido en el bronquio para el lóbulo inferior derecho y para el segmento basal posterior ipsilateral, de densidad liquida, sin realce tras la administración del medio de contraste. Pulmones hipoinsuflados. Opacidades en vidrio esmerilado en el segmento posterior del lóbulo superior derecho y apicoposterior del lóbulo superior izquierdo, que puede estar contexto cuadro inflamatorio infeccioso o por hipo ventilación. Atelectasia de los segmentos basales de ambos lóbulos inferiores. No se observa derrame pleural. Corazón de tamaño normal. Superficie pericárdica sin alteraciones. Grandes vasos mediastínicos de calibre conservados. Placas de ateroma parcialmente calcificadas en el arco aórtico, en vasos supraaórticos y arterias coronarias. No se observan linfonodos mediastínicos mayores de 10 mm. En el esqueleto torácico no se observan lesiones óseas destructivas. Cambios degenerativos dorsolumbares. Nódulo tiroideo izquierdo de 4 mm.

Impresión diagnóstica:
Engrosamiento bronquial bilateral con contenido endoluminal en el bronquio para lóbulo inferior derecho asociado a atelectasias bibasales, hallazgos que pueden estar en contexto de cuadro de aspiración. Opacidades en vidrio esmerilado en el segmento posterior del lóbulo superior derecho y apicoposterior de lóbulo superior izquierdo, que puede corresponder a cuadro inflamatorio-infeccioso o a hipoventilación. Ateromatosis aórtica, vasos supraaórticos y arterias coronarias. Nódulo tiroideo izquierdo.